TC DE TÓRAX

DESCRIPCIÓN DE HALLAZGOS:
Árbol traqueo-bronquial principal permeable. No se observan lesiones endobronquiales. Pulmones adecuadamente insuflados, sin imágenes de condensación ni nódulos. Se observan algunas opacidades en vidrio esmerilado ubicadas principalmente en segmentos basales y lóbulo medio. Escasas opacidades reticulares y nodulares en segmento basal lateral izquierdo, de carácter inespecífico. Enfisema pulmonar centrolobulillar y algunos quistes enfisematosos pequeños. Superficies pleurales y pericardio sin alteraciones. Corazón de tamaño normal. Grandes vasos mediastínicos de calibre y trayecto normales. Aterosclerosis aórtica. No se observan linfonodos aumentados de tamaño. Esqueleto torácico sin lesiones destructivas.

IMPRESIÓN:
Vidrio esmerilado de predominio en lóbulo medio, inespecífico, que puede corresponder a cambios inflamatorios u ocupación parcial del espacio aéreo por contenido hemático.